TC DE TÓRAX
HALLAZGOS: Árbol tráqueo-bronquial principal permeable. Conglomerado de adenopatías cervicales yugulares izquierdas, donde la mayor mide 22mm. Adenopatía submandibular izquierda de 8mm de diámetro. Gran conglomerado de adenopatías y masas axilares izquierdas, la mayor de 33mm. Grandes vasos mediastínicos de trayecto y calibre normal. La vena yugular izquierda se encuentra comprimida parcialmente pero sin signos de invasión por las adenopatías cervicales. Vena subclavia izquierda comprimida por las masas axilares izquierdas Pulmones bien insuflados, sin imágenes de condensación ni nódulos. No se observa derrame pleural. Corazón de tamaño normal. No se observan lesiones osteoliticas.
IMPRESIÓN: Conglomerado de adenopatías cervical y axilar izquierdo compatibles con metástasis de la patología de base.